TC de tórax

Descripción de hallazgos:
Traquea y vía aérea central permeable, de calibre normal. En ambos campos pulmonares persisten nódulos de menos de 5 mm, de distribución preferentemente subpleural, los cuales no han variado significativamente al comparar con estudio previo. Tampoco se advierte aparición de nuevos nódulos ni signos de linfangitis. Reservorio de quimioterapia en pared torácica superior izquierda, extremo distal de catéter en vena cava superior. No observo adenopatías mediastínicas hiliares ni supraclaviculares. Corazón y vasos del mediastino de calibre y trayecto normal, moderada lipomatosis mediastínica. No se demostró lesiones óseas.

Impresión:
Pequeños nódulos pulmonares indeterminados, estables. Resto del estudio sin cambios significativos.